Hallazgos: Engrosamiento bronquial bilateral. Grandes vasos mediastínicos de calibre y tamaño normales. Escasas placas cálcicas en la pared de la aorta.. No se observan imágenes de condensación. Escasas bandas atelectásicas subsegmentarias en segmento medial de lóbulo medio. Nódulo de 4 mm. en el segmento anterior del lóbulo superior derecho. No se observa derrame pleural ni neumotórax. Corazón de tamaño normal, sin derrame pericárdico. No se observan adenopatías mediastínicas mayores a 10 mm.
Impresión: Signos inflamatorios bronquiales relacionados al tabaquismo. Pequeño nódulo pulmonar derecho de naturaleza indeterminada. Ateromatosis cálcica aórtica.